TC DE TÓRAX
DESCRIPCIÓN DE HALLAZGOS: Árbol traqueo bronquial principal permeable. En el parénquima pulmonar no observo áreas de condensación, signos de compromiso intersticial ni masas pulmonares. No observo derrame pleural, ni pericárdico. Corazón de tamaño normal. Grandes vasos mediastínicos de calibre y trayecto conservado. Remanente tímico de tamaño normal para la edad del paciente. Derrame pericárdico laminar de distribución anterior.
IMPRESIÓN: Mínimo derrame pericardico.